Tomografía computada de tórax
Hallazgos: Árbol traqueo-bronquial principal permeable. Han aparecido pequeños focos de condensación peribroncovasculares de distribución periférica en el lóbulo inferior izquierdo y la língula. No se observa nódulos mayores de 4 mm. Patrón de atenuación en mosaico en el lóbulo inferior izquierdo y la língula, con áreas de menor atenuación y disminución del número de estructuras vasculares. Superficies pleurales y pericardio sin alteraciones. Corazón de tamaño normal. Grandes vasos mediastínicos de trayecto y calibre normales. Pequeña placas cálcicas en el arco aórtico. No se observa linfonodos mediastínicos aumentados de tamaño. Lesión expansiva, de aspecto no agresivo, en el arco posterior de la novena costilla derecha, sin cambios. Reservorio de quimioterapia en región pectoral derecha con extremo distal en vena cava superior. Signos de esófago - entero anastomosis, sin cambios. Nódulo tiroideo derecho de 12 mm, sin cambios.
Impresión: Examen sin evidencias de diseminación intratorácica. Focos de condensación en lóbulo inferior izquierdo y língula que pueden ser de origen inflamatorio o traducir neumonia organizada. Signos sugerentes de bronquiolitis constrictiva izquierda.